Tomografía computada de tórax
Hallazgos: Se logra adecuado contraste a nivel de arteria pulmonar y ramas segmentarias. No se observan defectos de llene sugerentes de trombos. Arteria pulmonar a nivel de la bifurcación de calibre normal, mide 24mm. Cámaras cardiacas de tamaño normal, sin desviación de septo y con relación VD/VI menor a 1. Árbol tráqueo-bronquial principal permeable. Grandes vasos mediastínicos de trayecto y calibre normal. Pulmones bien insuflados, sin nódulos sospechosos. Opacidad en la periferia del segmento inferior de la língula. No se observa derrame pleural. No se observa linfonodos mediastínicos aumentados de tamaño.
Impresión: Examen negativo para tromboembolismo pulmonar. Tenue opacidad en la periferia del segmento inferior de la língula, inespecífico.